Tomografía computada de tórax

Hallazgos:
Árbol tráqueo-bronquial principal permeable. Persisten múltiples nódulos pulmonares bilaterales, algunos de ellos cavitados. Todos los nódulos han aumentado de tamaño, por ej dos nódulos de mayor tamaño del LID han aumentado su diámetro a 23 y 19 mm (ambos medían 15 mm). Otro nódulo ubicado en este mismo lóbulo actualmente constituye una masa de ubicación subpleural de 32 mm (en el examen previo medía 8 mm). Superficies pleurales y pericardio sin alteraciones. Corazón de tamaño normal. Grandes vasos mediastínicos sin alteraciones. Como variante anatómica, existe arteria subclavia derecha aberrante. Ateromatosis cálcica aórtica. Reservorio de quimioterapia en región pectoral izquierda, con catéter subclavio derecho con su extremo en vena cava superior. No se observan linfonodos mediastínicos aumentados de tamaño. Persiste imagen esclerótica de 8 mm en el cuerpo vertebral T7, inespecífica, sin variaciones respecto a examen previo.

Impresión:
Aumento de tamaño de los nódulos pulmonares en control. Ateromatosis cálcica aórtica.